Hallazgos:
Árbol traqueo-bronquial principal permeable. No se identifican imágenes de condensación. Nódulo sólido de bordes espiculados, de 6 mm en el lóbulo medio (imagen 154). Superficies pleurales y pericardio sin alteraciones. Corazón de tamaño normal. Calcificaciones en arterias coronarias. Grandes vasos mediastínicos de trayecto y calibre normales. Ateromatosis en el arco aórtico, vasos supraaórticos y aorta descendente. Adenopatías mediastínicas en la de mayor tamaño paraesofágica de 20 mm. Esqueleto torácico sin lesiones traumáticas ni infiltrativas evidentes.

Impresión diagnóstica:
Nódulo de aspecto sospechoso en el lóbulo medio. Adenopatías mediastínicas. Ateromatosis aorto-coronaria